Informe de TC de tórax

Descripción de hallazgos:
Buena opacificación de la arteria pulmonar, con regular opacificación de las ramas. No se observan defectos de llene en el árbol arterial pulmonar sugerentes de trombos. Tronco de la arteria pulmonar de 25 mm de diámetro. Cámaras cardiacas de tamaño conservado, con relación VD/VI < 1. Grandes vasos mediastínicos sin alteraciones. No se observan linfonodos mediastínicos aumentados de tamaño. Leve derrame pleural bilateral. Pericardio sin alteraciones. Árbol traqueo-bronquial principal permeable. Atelectasias subsegmentarias bibasales. Esófago torácico con sonda enteral en su interior, cuyo extremo distal se ubica en el cuerpo gástrico. Pequeñas burbujas de aire en el espacio epidural en su segmento torácico. Esqueleto torácico sin lesiones traumáticas ni infiltrativas evidentes.

Impresión diagnóstica:
Examen sin evidencias de tromboembolismo pulmonar. Leve derrame pleural bilateral. Pequeñas burbujas en el espacio epidural, en su segmento torácico.